HALLAZGOS: Tubo endotraqueal a 2,7 cm de la carina. Bronquios principales permeables. Catéter venoso central con extremo distal en vena cava superior. Sonda nasoenteral avanzada a abdomen. Condensacion y atelectásia en los lóbulos inferiores, asociado a leve derrame pleural bilateral, de mayor cuantía a izquierda. Pleura sin engrosamientos evidentes ni realce con la administración del contraste. Vasos mediastínicos de calibre conservado, con placas ateromatosas calcificadas en aorta y arterias coronarias. No se observan linfonodos mediastínicos, hiliares ni parietales aumentados de tamaño. Corazón de tamaño normal. Artefacto de objeto metálico en anillo valvular aórtico y arterias coronarias. Pericardio sin alteraciones. Estructura ósea sin alteraciones significativas.
IMPRESIÓN DIAGNÓSTICA: Derrame pleural bilateral, asociado a condensación y atelectasia en los lóbulos inferiores. Ateromatosis cálcica aórtica y coronarias